TC DE TÓRAX

HALLAZGOS:
Se logra adecuado contraste a nivel de arteria pulmonar y ramas segmentarias. Se observan defectos de llene compatibles con trombos a nivel de ramas segmentarias anterior y posterior del LSD, rama interlobar derecha con extensión a lóbulo medio y segmentos basales y superior del LID, rama interlobar izquierda con extensión a língula y segmentos basales de LII. Arteria pulmonar a nivel de la bifurcación de calibre normal. Restantes grandes vasos mediastínicos de trayecto y calibre normal. Cámaras cardiacas de tamaño normal, sin desviación de septo y con relación VD/VI menor a 1. Árbol tráqueo-bronquial principal permeable. Pulmones bien insuflados, con una imagen de relleno alveolar periférica, de base pleural en el segmento superior del LID, sugerente de infarto pulmonar. No se observan nódulos sospechosos. No se observa derrame pleural. No se observa linfonodos mediastínicos aumentados de tamaño.

IMPRESIÓN:
Tromboembolismo pulmonar bilateral comprometiendo ambas arterias interlobares, con extensión a lóbulos inferiores, lóbulo medio y língula y compromiso de ramas segmentarias anterior y posterior del LSD. Opacidad periférica en el segmento superior del LID, sugerente de infarto pulmonar.